TC de tórax
Hallazgos: Vía aérea principal permeable. No se observan imágenes de condensación. Dos nódulos pulmonares de 3 mm en los segmentos basales posterior y lateral del lóbulo inferior izquierdo, estables en tamaño. No se observa derrame pleural ni neumotórax. Tronco de la arteria pulmonar de calibre conservado y permeable.}Reemplazo protésico de aorta ascendente, con leve aumento de la densidad del tejido adiposo circundante. Corazón aumentado de tamaño. Prótesis valvular mitral. Calcificaciones en arterias coronarias. Linfonodos mediastínicos de tamaño normal. Cambios quirúrgicos en esófago distal. Reservorio en pared torácica anterior izquierda con catéter con extremo en vena cava superior. Escasa representación de la vena subclavia y del tronco venoso braquiocefálico a izquierda. Esternotomía con alambres de cerclaje continuos. Clips quirúrgicos en mediastino anterior.
Impresión: Pequeños nódulos pulmonares izquierdos de naturaleza indeterminada, estables en tamaño. Cardiomegalia y cambios de aspecto post quirúrgico en relación a protesis de aorta ascendente y raíz aórtica. Posible trombosis crónica de vena subclavia y tronco venoso braquiocefálico a izquierda.